TC DE TÓRAX
HALLAZGOS: Árbol traqueobronquial principal permeable, con tubo endotraqueal a 28 mm de la carina. Atelectasia de gran parte de los lóbulos inferiores. No se observa focos de condensación. Derrame pleural laminar bilateral. No se observa neumotórax. Pericardio sin alteraciones. Corazón de tamaño normal. Grandes vasos mediastínicos de trayecto y calibre normal. Catéter venoso subclavio derecho con extremo distal en la aurícula derecha. No se observan linfonodos mediastínicos aumentados de tamaño. Esófago con sonda con extremo distal en estómago. Lesión hipodensa de bordes escleróticos de 6 mm en manubrio esternal, de aspecto no agresivo. Esqueleto torácico sin lesiones de aspecto destructivo. Trayecto lineal desde la piel hasta el plano muscular pretiroideo izquierdo hipodenso, con algunas burbujas de gas, de aproximadamente 25 mm de longitud y 3 mm de espesor, concordante con antecedente clínico. Clips quirúrgicos cervicales inferiores. No se observa colecciones líquidas ni neumomediastino.
IMPRESIÓN: Atelectasia de lóbulos inferiores. Derrame pleural laminar bilateral.